Informe de TC de tórax
Hallazgos: Examen técnicamente adecuado, con buena opacificación de la arteria pulmonar y sus ramas. No se observan defectos de llene en el árbol arterial pulmonar compatibles con trombos. Tronco de la arteria pulmonar de 20 mm de diámetro. Cámaras cardiacas de tamaño conservado, con relación VD/VI < 1. Ateromatosis coronaria. Aorta de calibre normal, presenta extensa ateromatosis aórtica y de vasos supra aórticos especialmente en la arteria subclavia izquierda. No se observan linfonodos mediastínicos aumentados de tamaño. Superficies pleurales y pericardio sin alteraciones. Árbol traqueo-bronquial principal permeable. Leve enfisema centrolobulillar y paraseptal. Múltiples opacidades centrolobulillares en el segmento posterior del lóbulo superior derecho, en el lóbulo medio, la língula y en los segmentos basales posteriores bilaterales, donde confluyen formando focos de condensación, el de mayor tamaño a derecha asociado a probable cavitación de 25 mm en el segmento basal lateral del LID, se identifica además una imagen quística de 25 mm en el segmento posterior del LID sin cambios respecto a estudio previo. Esqueleto torácico sin lesiones infiltrativas evidentes.
Impresión: Examen sin evidencias de tromboembolismo pulmonar. Neumonía multifocal, con probable cavitación en el lóbulo inferior derecho. Leve enfisema pulmonar. Ateromatosis aórtica, de vasos supraaórticos y coronaria.